INFORME DE TC DE TÓRAX
HALLAZGOS: Árbol traqueo bronquial principal permeable. Pequeño nódulo sólido paracisural en el segmento anterior del lóbulo superior derecho que mide 5 mm, con aspecto de linfonodo intrapulmonar. No se observan imágenes de condensación. No se observan linfonodos mediastínicos aumentados de tamaño. Corazón de tamaño normal. Grandes vasos mediastínicos de trayecto y calibre normal, permeables. Superficies pleurales y pericárdicas sin alteraciones. No se observa derrame pleural. Esqueleto torácico sin lesiones destructivas.
IMPRESIÓN: Examen sin hallazgos patológicos.